Informe de TC de tórax
Descripción de hallazgos: Árbol traqueo-bronquial principal permeable. No observo imágenes de condensación ni vidrio esmerilado. Nódulos calcificados benignos del lóbulo superior izquierdo (imagen 141 y 153), sin cambios. No han aparecido nódulos sospechosos. Superficies pleurales y pericardio sin alteraciones. Corazón de tamaño normal. Grandes vasos mediastínicos de trayecto y calibre normales. No se observan linfonodos mediastínicos ni axilares mayores a 10 mm. Esqueleto torácico sin lesiones infiltrativas ni traumáticas. Tiroides de tamaño y atenuación normal. Reservorio de quimioterapia en región pectoral derecha con extremo del catéter en la vena cava superior.
Impresión: Examen sin evidencias de diseminación torácica.